Tomografía computada de tórax
Hallazgos: Enfermedad pulmonar difusa caracterizada fundamentalmente por panal, asociada a bronquiectasias y bronquioloectasias por tracción. Este compromiso tiene distribución periférica y central. No se observa foco de condensación. No se observa derrame pleural. El árbol traqueobronquial principal se observa permeable. En el lóbulo superior izquierdo se observan algunas áreas de enfisema paraseptal asociado con formación de bulas. Ateromatosis cálcica aórtica y coronaria. En mediastino medio se observan algunos linfonodos discretamente aumentados de volumen.
Impresión: Los hallazgos descritos son compatibles con fibrosis pulmonar en estadio final.